TC DE TÓRAX

HALLAZGOS:
Árbol traqueo-bronquial principal permeable. Leve engrosamiento de las paredes bronquiales. Pulmones sin imágenes de condensación. Nódulo sólido de 5 mm en el segmento basal posterior del LII (imagen 331). Dos nódulos cisurales en LSD y LII, con el aspecto de linfonodos intrapulmonares. Fina línea atelectásica en língula. Superficies pleurales y pericardio sin alteraciones. Corazón de tamaño normal. Grandes vasos mediastínicos de trayecto y calibre normales. Algunos linfonodos mediastínicos de tamaño normal Linfoadenopatías axilares a derecha, donde miden hasta 19 mm. Esqueleto torácico sin lesiones.

IMPRESIÓN:
Nódulo pulmonar sólido en LII, de aspecto indeterminado. Linfoadenopatías axilares derechas, inespecíficas.